TC de tórax
Descripción de hallazgos: Árbol traqueo-bronquial principal permeable. Leve disminución de calibre del bronquio fuente derecho. Secreciones endobronquiales del tercio interior de la tráquea y en la emergencia del bronquio derecho. Pulmones adecuadamente insuflados. Múltiples nódulos pulmonares bilaterales, de distribución aleatoria, algunos de ellos parcialmente confluentes, mayor a derecha de predominio en el segmento anterior de lóbulo superior derecho y segmento lateral del lóbulo medio. Engrosamiento septal liso bilateral e interlobulillar bilateral, mayor hacia los lóbulos superiores y a derecha. No se observan derrame pleural. Leve derrame pericárdico. Corazón de tamaño normal. Grandes vasos mediastínicos de trayecto y calibre normales. Se identifica defectos de llene central, con dilatación de las arteria subsegmentaria hacia el segmento basal lateral derecho y del segmento basal anterior a izquierda, compatible con trombosis Múltiples conglomerados adenopáticos mediastínicos, alguno de ellos con centro necrotico, de hasta 38 mm en situación subcarinal.
Impresión diagnóstica: Signos tomográficos de tromboembolismo pulmonar bilateral agudo, hacia las arterias subsegmentarias Múltiples nódulos pulmonares bilaterales, de distribución aleatoria, sugerentes de implantes secundarios. Signos tomográficos de linfangitis carcinomatosa. Múltiples adenopatías mediastínicas, que impresionan de aspecto secundario. Leve derrame pericárdico. Avisado a medico residente (Dr. [NOMBRE])